TOMOGRAFÍA COMPUTADA DE TÓRAX
HALLAZGOS: Se cuenta con imágenes de septiembre de 2018. Hallazgos. Vía aérea principal permeable. No se observa focos de condensación ni nódulos pulmonares. Tampoco derrame pleural. Nódulo ovalado bien delimitado extrapleural basal izquierdo, en relación al 11º espacio intercostal, de baja densidad, homogéneo, sin calcificaciones, mide aproximadamente 69 x 29 x 48 mm, aparentemente hay un fino plano de clivaje entre la lesión y la musculatura paravertebral dorsal. Esta lesión no presenta variación significativa de tamaño respecto a examen previo. Grandes vasos mediastínicos permeables y de calibre normal. Pequeñas calcificaciones parietales en aorta descendente. No se observaron adenopatías. Corazón de tamaño normal. Calcificaciones en arteria coronaria DA. Sin lesiones óseas de carácter agresivo. Particular, no se observa erosión costal a izquierda.
IMPRESIÓN: Nódulo extrapleural intercostal basal derecho, de aspecto neoplásico, por sus características puede corresponder a un tumor de origen neural, estable en tamaño. Ateromatosis aortocoronaria.